HALLAZGOS: Tráquea y bronquios principales permeables. Tubo de traqueostomía con su porción distal a 46 mm de la carina. Engrosamiento bronquial difuso y algunos tapones mucosos de la vía aérea distal principalmente en língula y lóbulos inferiores. Nódulos centrolobulillares algunos de distribución en “árbol en brote” en los segmentos posterior del lóbulo superior izquierdo, língula y lóbulos inferiores. Focos de condensación en lóbulos inferiores y segmento apicoposterior del lóbulo superior izquierdo y lingular, de similar de extensión que en exámenes previos, con áreas centrales líquidas en lóbulos inferiores y algunas cavitaciones a derecha, estas últimas mayores en comparación a examen previo. Leve derrame pleural bilateral. Enfisema paraseptal bilateral leve. Catéter venoso central subclavio izquierdo con su extremo distal en aurícula derecha. Corazón de tamaño normal. Calcificaciones en las paredes aorticas y coronarias. Superficie pericárdica sin alteraciones. Oclusión del origen y segmento proximal de la arteria subclavia izquierda con placas ateromatosas parcialmente calcificadas. Linfonodos mediastínicos prevasculares, paratraqueal inferior derecha y subaórticas de 11 mm. Esqueleto torácico sin lesiones traumáticas ni infiltrativas evidentes. Osteocondrosis dorso-lumbar. Enostosis vertebrales, costocondral y escapula izquierda. Sonda enteral con extremo distal en el esófago distal.
IMPRESIÓN: Focos de condensación y nódulos centrolobulillares bilaterales y de similar extensión que en examen previo, con aumento de las cavitaciones en el lóbulo inferior derecho. Leve derrame pleural bilateral, de disminución. Adenopatías mediastínicas. Ateromatosis cálcica aortica y coronaria. Oclusión del segmento proximal de la arteria subclavia izquierda. Sonda enteral mal posicionada. Leve enfisema paraseptal.